Informe de TC de tórax
Hallazgos: Árbol tráqueo-bronquial principal permeable. A nivel intraluminal de la tráquea se observa densidad de partes blandas y aire compatible con secreciones. Pulmones bien insuflados. En el lóbulo inferior izquierdo se observa extensa imagen de vidrio esmerilado con algunas áreas de condensación en su interior. No se observan nódulos. No se observa derrame pleural. Grandes vasos mediastínicos de trayecto y calibre normal. Calcificaciones parietales de la aorta toráxica y de las coronarias. Gruesas calcificaciones en relación al anillo de la válvula mitral. No se observa linfonodos mediastínicos aumentados de tamaño. Corazón de tamaño normal.
Impresión: Sin hallazgos sugerentes de TBC. Los hallazgos descritos en el lóbulo inferior izquierdo impresionan estar en el contexto de cuadro infeccioso en evolución.